Informe de TC de tórax

Descripción de hallazgos:
Tráquea y vía aérea central permeable de calibre normal. Pulmones de volumen y arquitectura normales, existe derrame pleural a derecha, de leve cuantía, sin realce ni evidencias de encapsulamiento. Atelectasia pasiva y banda lineal retráctil de aspecto residual en relación al derrame. Enfisema pulmonar de leve cuantía. Corazón y los vasos del mediastino son de calibre y trayecto normales, no observo derrame pericárdico. Leve aumento de tamaño de los ganglios del hilio pulmonar derecho, de hasta 5 mm.

Impresión diagnóstica:
Derrame pleural derecho de leve cuantía. Banda parenquimatosa y atelectasia parcial de lóbulo inferior derecho asociados, con adenopatías del hilio derecho de aspecto reactivas.